Informe de TC de tórax

Descripción de hallazgos:
Árbol tráqueo-bronquial principal permeable. Grandes vasos mediastínicos de trayecto y calibre normales. Calcificaciones parietales aorticas y de arteria subclavia izquierda. Nódulo de 5 mm, en la periferia del segmento superior de la língula. Nódulo de 3 mm en el segmento superior del LII. Nodulo de 3 mm en segmento lateral del LM. Nódulo de 3 mm. en segmento basal lateral del LID. Gruesa banda atelectasia del tercio medio a izquierda. No se observa derrame pleural. No se observa linfonodos mediastínicos aumentados de tamaño. Corazón de tamaño normal. Colapso y esclerosis de platillos vertebrales superiores D3 y D4, sugerente de fractura no reciente.

Impresión:
Nódulos pulmonares de naturaleza indeterminada. Atelectasia a izquierda.